TC DE TÓRAX
HALLAZGOS: Nódulo del lóbulo inferior derecho, de 11 mm, de diámetro, que tiene una densidad espontánea de aproximadamente 90UH, que no varía significativamente tras la inyección de contraste y medición en distintas fases. El nódulo descrito no presenta calcificaciones ni áreas adiposas. No observo otros nódulos. Corazón y vasos del mediastino de calibre y trayecto normales, no hay adenopatías.
IMPRESIÓN: Nódulo benigno del lóbulo inferior derecho, con leve disminución progresiva de tamaño desde año 2009. No observo nuevos nódulos ni otras alteraciones en este examen.